TC de tórax

Hallazgos:
Se obtiene adecuada opacificación de la arteria pulmonar y de sus ramas. No se identifica defectos de llenado luminales sugerentes de trombo hasta las arterias subsegmentarias. Arteria pulmonar de tamaño normal (19 mm). Cámaras cardiacas de tamaño normal. Relación ventrículo derecho/ventrículo izquierdo menor a 1. No se observa derrame pericárdico. Grandes vasos mediastínicos de calibre y trayecto normales. Placas de ateroma calcificadas aórticas, algunas de ellas ulceradas. Linfonodos mediastínicos menores de 10 mm en ubicaciones cervical, pretraqueal, subcarinal y aorto-pulmonar. Árbol tráqueo-bronquial principal permeable. Pulmones bien insuflados, sin focos de condensación. Persiste el nódulo en vidrio esmerilado de 9 mm en el segmento apical del lóbulo superior derecho. No se observa derrame pleural.

Impresión:
Examen negativo para tromboembolismo pulmonar. Resto del examen sin variaciones.